Tomografía computada de tórax
Hallazgos: Enfisema pulmonar. Persisten los focos de condensación pulmonar en ambos lóbulos inferiores, que han disminuido levemente al comparar con estudio anterior. Se han agregado pequeños focos de densidad en vidrio esmerilado peribronquial en los lóbulos superiores. No se observa derrame pleural. Corazón de tamaño normal. Grandes vasos de trayecto y calibre conservado. No se observa linfonodos hiliares o mediastínicos aumentados de tamaño. Tubo traqueal a 6 cm de la carina.
Impresión: Enfisema pulmonar. Persistencia de los focos de condensación en ambos lóbulos inferiores. Aparición de pequeñas opacidades en vidrio peribroncovascular de aspecto infeccioso en los lóbulos superiores.